Hallazgos: Se obtiene adecuado contraste de la arteria pulmonar y sus ramas sin identificarse defectos de llene evidentes, ni tampoco a nivel de las ramas segmentarias y subsegmentarias. El tronco de la arteria pulmonar presenta un diámetro de 2.5 cm. Corazón de adecuado tamaño, en especial la relación ventrículo derecho-ventrículo izquierdo se encuentra conservada. Puentes quirúrgicos aorto coronarios y mamaria interna izquierda. Electrodos de monitorización epicárdico. La aorta descendente presenta una dilatación fusiforme que alcanza un diámetro máximo de hasta 4.5 cm., recuperando su calibre a nivel de la unión toracoabdominal, presenta ateromatosis difusa, con placas mixtas de superficie irregular. El árbol traqueobroquial se encuentra permeable. No se observan linfonodos mediastínicos aumentados de tamaño de carácter patológico. Extenso enfisema paraseptal de distribución bilateral, mayor en los apices. Atelectasia subsegmentaria basal izquierda, asociado a mínimo derrame pleural.
Impresión diagnóstica: Examen negativo para TEP. Aneurisma fusiforme de la aorta descendente. Ateromatosis difusa de la aorta torácica.